TC de tórax
Hallazgos: Árbol traqueo-bronquial principal permeable. Bandas pleuroparenquimatosas apicales bilaterales, sin cambios. Pulmones adecuadamente insuflados, sin foco de condensación. Nódulo pulmonar periférico de 6,5 (66 mm3) mm en el LSD (imagen 99) sin cambios. El nódulo pulmonar inferior izquierdo ha disminuido levemente de tamaño, actualmente mide 6 (108 mm3) (imagen 207). No han aparecido otros nódulos. No se observa derrame pleural. Corazón de tamaño normal. Pericardio sin alteraciones. Grandes vasos mediastínicos de trayecto y calibre normales. No se observan linfonodos mediastínicos aumentados de tamaño. Esqueleto torácico sin lesiones.
Impresión diagnóstica: Nódulos pulmonares estables.